TC de tórax
Hallazgos: Tráquea y bronquios de calibre normal, permeables. Importante ascenso del hemidiafragma derecho. Engrosamiento intersticial reticular periférico, de predominio en las bases y en el pulmón derecho, asociado a bronquiectasias y bronquiolectasias por tracción. Patrón de atenuación en mosaico, con moderado vidrio esmerilado difuso pulmonar bilateral, de distribución parcheada perihiliar y predominio en lóbulo superior derecho y mínimo engrosamiento septal liso. Panalización y disminución de volumen del lóbulo medio. No se identifica áreas de condensación ni nódulos de carácter sospechoso. No hay evidencias de derrame pleural. Corazón de tamaño normal. No se observa derrame pericárdico. Arteria pulmonar de calibre normal. Aorta de calibre y trayecto normales. No se observa adenopatías mediastínicas. No se identifica lesiones óseas destructivas. Osteopenia difusa. Pequeña calcificación mamaria izquierda.
Impresión: Enfermedad intersticial pulmonar fibrosante, inconsistente con UIP. En el diagnóstico diferencial considerar vasculitis o colagenopatía. Vidrio esmerilado bilateral de predominio superior, que puede ser de origen inflamatorio o estar en contexto de enfermedad de base.